TC DE TÓRAX
DESCRIPCIÓN DE HALLAZGOS: Árbol tráqueo-bronquial principal permeable. En parénquima pulmonar no observo focos de condensación ni masas pulmonares. Hay un nódulo aplanado de base pleural en el segmento basal anterior del lóbulo inferior derecho, que mide 4 mm. No observo derrame pleural. No observo neumotórax. En el mediastino no hay adenopatías y las estructuras vasculares son de calibre normal. No observo alteraciones pericárdicas. En la porción visible de la pared torácica no observo alteraciones significativas.
IMPRESIÓN DIAGNÓSTICA: Pequeño nódulo pulmonar basal derecho, de aspecto tomográfico benigno.